Informe de TC de tórax
Hallazgos: Arbol traqueo bronquial principal permeable. Derrame pleural leve asociado a atelectasia pasiva basal izquierda. No se observan focos de condensacion ni nodulos pulmonares mayores a 3 mm. Grandes vasos mediastinicos de calibre normal. Corazon de tamaño normal. Pericardio sin alteraciones. No se observan linfonodos mediastinicos mayores a 10mm. Esofagoyeyuno anastomosis. Cambios degenerativos columna dorsal. Escaso neumoperitoneo.
Impresión diagnóstica: Sin signos de diseminación intratorácica de su enfermedad de base. Derrame pleural leve, asociado a atelectasia pasiva basal izquierda.